Informe de TC de tórax
Hallazgos: Vía aérea central permeable. En el segmento lateral del lóbulo medio persiste nódulo pulmonar ya descrito en estudios previos, sin variación. No observo otros nódulos pulmonares. No hay derrame pleural ni pericárdico. Banda atelectásica del segmento lingular inferior. Aorta torácica y arteria pulmonar de calibre y trayecto normal. Corazón de tamaño normal. No hay alteraciones pericárdicas. No hay adenopatías axilares ni supraclaviculares. Cambios postquirúrgicos de aspecto cicatricial en la región dorsal derecha. En relación a esta área no se observa masa ni cambios significativos respecto a estudio previo.
Impresión: Nódulo de aspecto benigno del lóbulo medio. Cambios postquirúrgicos de la región dorsal, sin evidencia a este método de una masa actual.